INFORME DE TC DE TÓRAX
HALLAZGOS: Tráquea y vía aérea principal permeable. Discreto engrosamiento bronquial. Pulmones de volumen adecuado. No se observan focos de condensación. Nódulo sólido de 6 mm (antes 4 mm) en el segmento ápico-posterior del LSI (im 42). Resto de los nódulos sin variaciones de tamaño. No se identifican nuevos nódulos. Superficies pleurales y pericardio sin alteraciones. No se aprecia derrame pleural. Corazón de tamaño normal. Grandes vasos mediastínicos de calibre y trayecto normales. No se observa adenopatías hiliares ni supraclaviculares. Algunos nódulos sólidos menores de 10 mm en el mediastino anterior, posiblemente linfonodos. Esqueleto torácico sin lesiones infiltrativas ni traumáticas. Reservorio de QT en región pectoral izquierda, con extremo distal del catéter en la vena innominada.
IMPRESIÓN: Control de nódulos pulmonares, con aumento de tamaño de uno de ellos en el LSI, según lo descrito. Resto sin cambios significativos.